TOMOGRAFÍA COMPUTADA DE TÓRAX

HALLAZGOS:
Vía aérea central permeable. No han aparecido focos de condensación pulmonar. Similar tamaño y morfología del nódulo pulmonar con calcificación central del segmento lingular inferior (imagen 193) desde 2016, benigno. No han aparecido otros nódulos. Corazón de tamaño normal. Superficie pleural y pericardio sin alteraciones. Grandes vasos mediastínicos de trayecto calibre normal. Pequeñas placas de ateroma cálcicas en aorta. No se observa linfonodos mediastínicos, hiliares ni axilares aumentados de tamaño. Fractura consolidada del arco anterior de la sexta costilla derecha. Hernia de Bochdalek a izquierda con contenido adiposo, no complicada.

IMPRESIÓN:
Examen sin evidencia de diseminación torácica. Ateromatosis aórtica.